TC de tórax

Hallazgos:
Árbol traqueo-bronquial principal permeable. Pulmones adecuadamente insuflados. Múltiples pequeños nódulos centrolobulillares en vidrio esmerilado, de predominio apical bilaterales, que no representan cambios significativos respecto a examen previo. Nódulo en vidrio esmerilado en el segmento apical del lóbulo superior derecho, de leve mayor tamaño, y de 6 mm y previamente medía 4 mm (imagen 62). Superficies pleurales y pericardio sin alteraciones. Corazón de tamaño normal. Grandes vasos mediastínicos de trayecto y calibre normales. No se observa linfonodos mediastínicos aumentados de tamaño. Espondilosis dorsal, resto del esqueleto torácico sin lesiones. Adenomas suprarrenales bilaterales, el mayor a izquierda, ya descrito en estudios previos.

Impresión diagnóstica:
Signos de bronquiolitis respiratoria en relación con tabaquismo. Nódulo vidrio esmerilado apical derecho, de leve mayor tamaño en examen previo. Se sugiere controlar en 6 - 12 meses.